Tomografía computada de tórax

Antecedentes:
Obs enfermedad pulmonar difusa.

Descripción de hallazgos:
Vía aérea permeable. Engrosamiento de paredes bronquiales y bronquiolares con leve aspecto arrosariado. Patrón de atenuación en mosaico bilateral con áreas de baja atenuación que impresionan dadas por atrapamiento aéreo, que alternan con otras de mayor densidad y otras normales, particularmente en los lóbulos inferiores. No se observan focos de condensación ni nódulos mayores 5 mm. Enfisema pulmonar de predominio centrolobulillar leve. No se observa derrame pleural. Aorta de trayecto y calibre normal. Placas de calcio en la pared aórtica y arterias coronarias (mayor que lo esperado para su edad). Corazón de tamaño normal. Linfonodos hiliares y mediastínicos de tamaño normal. Esófago de grosor conservado. Cambios degenerativos de columna dorsal.

Impresión:
Patrón de atenuación en vidrio esmerilado y mosaico con atrapamiento aéreo que sugiere una alveolitis extrínseca. Una EPD relacionada al tabaco parece menos probable. Enfisema pulmonar. Aterosclerosis aórtica y coronaria